Tomografía computada de tórax
Hallazgos: Examen técnicamente adecuado. No se observa hematoma intramural, flap de disección ni cambios inflamatorios perivasculares, Aorta torácica de calibre normal. Extensa ateromatosis parcialmente calcificada aortica y supraaórtica, con estenosis alrededor del 50% del origen de la arteria subclavia izquierda, sin variaciones significativas. Placas ulceradas en aorta descendente de la aorta sin cambios. No se observa defectos de llene en el árbol arterial pulmonar principal compatibles con trombos. Tronco de la arteria pulmonar de 24 mm de diámetro, sin cambios. Cámaras cardiacas de tamaño conservado, con adecuada relación VD/VI < 1. Ateromatosis coronaria, sin cambios significativos. Stent en arteria coronaria DA. Pericardio sin alteraciones. Calcificación pleural anterior derecha, sin cambios. El resto de la superficie pleural sin alteraciones. No se observa linfonodos mediastínicos aumentados de tamaño. Árbol traqueo-bronquial principal permeable, con secreciones en su interior. Bronquiectasias varicosas y cilíndricas, predominantemente en lóbulos medio, língula y lóbulos inferiores. Panal de distribución subpleural, asociado a retículo y bronquiectasias por tracción bilateral, de predominio en lóbulos inferiores, de mayor extensión que en examen previo, particularmente aumentó la panalización. Leve enfisema paraseptal y centrolobulillar. Nódulo sólido de 3 mm del LSD (imagen 43), sin cambios. No se observa nódulos sospechosos. Esqueleto torácico sin lesiones óseas destructivas ni traumáticas.
Impresión: Extensa enfermedad ateromatosa aórtica, coronaria y supra-aórtica, con placas de aspecto vulnerable en aorta descendente y arco aórtico, sin cambios significativos. Progresión de la enfermedad pulmonar difusa fibrótica con patrón de UIP, asociada a enfisema pulmonar.